Descripción de hallazgos:
Árbol traqueobronquial principal permeable. Leve engrosamiento de aspecto inflamatorio de paredes bronquiales hacia lóbulos inferiores. Parénquima pulmonar insuflado, no observo foco de consolidación. Pequeñas imágenes de impactación mucosa bronquial. Nódulo de 4 mm en lóbulo inferior derecho (imagen 181). Superficies pleurales, pericardio sin alteraciones. Se no se demostró adenopatías mediastínicas. Corazón y grandes vasos de calibre y trayecto normal, moderada calcificación de la pared aórtica.

Impresión:
Nódulo pulmonar de aspecto indeterminado, se sugiere controlar con TAC en un año. Cambios inflamatorios de la vía aérea. Ateromatosis aórtica.